Tomografía computada de tórax

Hallazgos:
En este control ya no se observa el cuerpo extraño esofágico a nivel del tercio medio, se observan a este nivel dos clips quirúrgicos. Persiste el aumento de densidad del tejido adiposo adyacente con algunas burbujas de aire extraluminal. No se observan colecciones evidentes a este nivel. Ha aparecido enfisema en región cervical, subpleural apical izquierdo, del canal raquídeo en región torácica alta y en musculatura paravertebral y subcutaneo dorsal izquierdos. Árbol tráqueo-bronquial principal permeable. Pulmones bien insuflados, sin imágenes de condensación ni nódulos sospechosos. No se observa derrame pleural. Adenopatías paratraqueales izquierdas superiores sin cambios. Grandes vasos mediastínicos de trayecto y calibre normal. Corazón de tamaño normal. Sonda enteral con extremo distal en yeyuno proximal.

Impresión:
Control de extracción de cuerpo extraño esofágico persistiendo cambios inflamatorios adyacentes, sin colecciones asociadas.